Hallazgos: Pulmones levemente hipoinsuflados, con atelectasias subsegmentarias en ambas bases. Árbol traqueo-bronquial principal permeable. No se observa focos de condensación. Múltiples nódulos pulmonares sólidos bilaterales de hasta 20 mm, con aspecto de metástasis. No se observa engrosamiento ni derrame pleural. Tampoco hay neumotórax. Corazón de tamaño normal. No se observa derrame pericárdico. El tronco de la arteria pulmonar mide 32 mm. El resto los grandes vasos mediastínicos presentan trayecto y calibre conservados. No se identifican adenopatías hiliares ni mediastínicas. En la mama izquierda se identifica una gran masa sólida heterogénea con áreas hipodensas que mide 12 cm, la cual impresiona comprometer el plano cutáneo y muscular pectoral. Se asocia a adenopatías axilares de hasta 2 cm. Existe además circulación colateral en la pared torácica anterior y en la región axilar dependientes de la vena mamaria interna derecha y subclavia izquierda. Las porciones visibles del esqueleto no muestran lesiones óseas traumáticas ni destructivas. Hígado aumentado de tamaño, a expensas de incontables lesiones focales hipodensas con aspecto de metástasis. Vesícula parcialmente visible, con un cálculo de 15 mm en su interior.
Impresión diagnóstica: Compatible con cáncer de mama izquierda conocido, con probable compromiso del plano cutáneo y muscular, asociado a adenopatías axilares izquierdas y a metástasis pulmonares y hepáticas. Las regiones hipodensas de la masa pueden corresponder a áreas necróticas y/o abscedadas. Aumento de diámetro de la arteria pulmonar, que puede estar en contexto de hipertensión pulmonar. Colecistolitiasis.